TC de tórax

Hallazgos:
Árbol tráqueo-bronquial principal permeable. Ascenso del diafragma y atelectasia pasiva basal bilateral. Pulmones sin imágenes de condensación. Opacidades reticulares periféricas bilaterales de predominio hacia ambas bases. Nódulo de 7 mm en el segmento basal lateral del LII. No se aprecian otros nódulos. Superficies pleural y pericárdica sin alteraciones. No se observa linfonodos mediastínicos aumentados de tamaño. Linfonodo hiliar derecho, menor a 10 mm en el eje corto. Corazón de tamaño normal. Grandes vasos mediastínicos de trayecto y calibre normal. Esqueleto óseo torácico sin lesiones destructivas. Nódulo sólido tiroideo izquierdo de hasta 20 mm.

Impresión:
Pequeño nódulo pulmonar en el LII, de aspecto indeterminado. Nódulo tiroideo izquierdo. Densidades reticulares periféricas bilaterales, que pueden estar en contexto de una enfermedad intresticial inicial.